Tomografía computada de tórax

Hallazgos:
Estudio con artefactos de movimiento respiratorio. Árbol traqueobronquial principal permeable. Leve engrosamiento de las paredes bronquiales. Leve dilatación bronquial en el lóbulo medio. Bandas atelectásicas en bases pulmonares, LM y língula. Parénquima pulmonar sin imágenes de condensación. Nódulo calcificado de 6 mm del lóbulo inferior izquierdo, benigno. No se observa nódulos sospechosos. (Imagen 50). Superficies pleurales y pericardio sin alteraciones. Corazón de tamaño aumentado. Ateromatosis aortocoronaria. Grandes vasos mediastínicos de trayecto y calibre normales. Imagen nodular ovalada retrocrural derecha con densidad líquido, que impresiona corresponder a cisterna linfática. Cambios degenerativos de la columna dorsal. No se observan lesiones infiltrativas. Pequeño nódulo hipodenso hepático izquierdo de aspecto quístico. Nódulo renal exofítico derecho de 39 mm. Cálculos en el lumen vesicular.

Impresión:
Ateromatosis aortocoronaria. Colelitiasis.